Tomografía computada de tórax
Descripción de hallazgos: Árbol traqueo-bronquial principal permeable. Nódulos paracisurales adyacente a las cisuras mayores, que impresionan corresponder a linfonodos. Áreas parcheadas de retículo y bronquioloectasias por tracción bilaterales con distribución peribroncovascular y periférica sin un predominio categórico en el eje craneo caudal. No se observa panal. No se observa derrame pleural y pericárdico. Corazón de tamaño normal. Grandes vasos mediastínicos de trayecto y calibre normales. Ateromatosis aortocoronaria. No se observan linfonodos mediastínicos aumentados de tamaño. Esqueleto torácico sin lesiones traumáticas ni infiltrativas evidentes.
Impresión: Signos de enfermedad pulmonar intersticial difusa, con elementos de fibrosis . Por la distribución peribroncovascular se sugiere considerar neumonitis por hipersensibilidad y enfermedad del tejido conectivo. Ateromatosis aortocoronaria.